Antecedentes clínicos: Tabaquismo.
Hallazgos: Árbol traqueo-bronquial principal permeable. No se observan focos de condensación ni nódulos de carácter sospechoso. Pequeño nódulo sólido de 2 mm en el segmento posterior del lóbulo superior izquierdo (imagen 70), inespecífico. Bandas atelectásicas en segmentos anterior del lóbulo superior derecho y basales mediales bilaterales. Trazas de enfisema centrolobulillar. Superficies pleurales y pericardio sin alteraciones. Cámaras cardíacas de tamaño normal, en el lumen de la aurícula izquierda se observa una banda hipodensa de 3 mm de espesor, en este estudio no gatillado. Grandes vasos mediastínicos de calibre y trayecto normal. El tronco de arteria pulmonar mide 24 mm. Ateromatosis aórtica calcificada y no calcificada. No se identifican adenopatías hiliares o mediastínicas. Esqueleto visible sin lesiones de aspecto agresivo. Calcificaciones gruesas en la cisura para el ligamento falciforme.
Impresión diagnóstica: Banda intraluminal en aurícula izquierda, inespecífica, ¿cor triatriatum?. Se sugiere caracterizar con ecocardiografía. Mínimo enfisema pulmonar. Ateromatosis aórtica.